TC de tórax

Hallazgos:
Árbol traqueo-bronquial principal permeable. Leve dilatación bronquial bilateral cilíndrica bilateral, mayor en las bases, sin cambios significativos. Tenues opacidades en vidrio esmerilado peribroncovasculares parcheadas bilaterales, de similar densidad y extensión. No se observa focos de condensación ni nódulos pulmonares de carácter sospechoso. Tampoco otras nuevas opacidades pulmonares. No se identifica derrame pleural ni pericárdico. Corazón de tamaño conservado. Calcificaciones en vasos coronarios. Ateromatosis calcificada aórtica y de los vasos supraaórticos. Dilatación focal de 33 mm de la aorta descendente, sin cambios. Catéter venoso central yugular derecho, con el extremo distal en la vena cava superior, sin cambios de posición. No se observan linfonodos mediastínicos ni hiliares mayores a 10 mm. Esqueleto torácico sin lesiones de aspecto agresivo. Fracturas antiguas de arcos costales anteriores derechos. Adenoma suprarrenal izquierdo y lesión hipodensa renal izquierda de aspecto quístico, sin cambios.

Impresión:
Vidrio esmerilado bilateral persistente, sin cambios significativos, posiblemente corresponda a enfermedad intersticial. Algunas bronquiectasias bilaterales. Ateromatosis aortocoronaria.